TOMOGRAFÍA COMPUTADA DE TÓRAX

DESCRIPCIÓN DE HALLAZGOS:
Árbol tráqueo-bronquial principal permeable. Grandes vasos mediastínicos de trayecto y calibre normal. Pulmones bien insuflados, sin imágenes de condensación. No se observa variación de los nódulos descritos en examen previo. Son todos ellos menores de 5 mm, el mayor de los cuales se ubica en el LSI. No han aparecido otros nódulos. No se observa derrame pleural. No se observa linfonodos mediastínicos aumentados de tamaño. Corazón de tamaño normal.

IMPRESIÓN DIAGNÓSTICA:
Control de neoplasia en quimioterapia. Nódulos pulmonares estables al comparar con estudio anterior